TC de tórax
Hallazgos: Tráquea y bronquios permeables. Múltiples nódulos calcificados de aspecto benigno de hasta 8 mm sin un claro predominio espacial. No se observan focos de condensación ni otros nódulos pulmonares. No se observa derrame pleural ni pericárdico. Corazón de tamaño conservado. Grandes vasos mediastínicos de calibre conservado. Múltiples linfonodos calcificados perihiliares. No se observan linfonodos mediastínicos mayores a 10 mm. No se observan lesiones óseas traumáticas ni destructivas.
Impresión: Numerosos granulomas pulmonares calcificados, de aspecto secuelar.